Tomografía computada de tórax
Hallazgos: Vía aérea principal permeable. Engrosamiento septal liso pulmonar bilateral difuso y del intersticio axial. Pequeños focos de condensación - atelectasia peribroncovasculares en los segmentos basales de los lóbulos inferiores. Leve derrame pleural bilateral. No se identifican nódulos pulmonares. Grandes vasos mediastínicos de calibre normal. Corazón de tamaño normal. Moderado derrame pericárdico, con bolsillo anterior basal de 17 mm de espesor. Linfonodos paratraqueal inferior derecho 10 mm y diafragmático anterior derecho de 7 mm, inespecíficos. No se observan lesiones óseas de aspecto agresivo.
Impresión: Signos de edema intersticial pulmonar. Leve derrame pleural bilateral. Moderado derrame pericárdico. Focos de condensación - atelectasia bibasales.